Descripción de hallazgos:
Árbol traqueobronquial principal permeable. Pulmones adecuadamente insuflados. Bandas de retracción parenquimatosa de aspecto cicatricial en el lóbulo superior izquierdo. En el seno costofrénico derecho se observa un nódulo parcialmente delimitado de 6 mm (imagen 262). No observo derrame pleural ni pericárdico. Silueta cardíaca de tamaño normal. Grandes vasos del mediastino de configuración habitual, sin adenopatías mediastínicas. Leve calcificación aórtica. Superficies pleurales, pericardio sin alteraciones. En la estructura ósea del tórax no observo lesiones destructivas.

Impresión diagnóstica:
Cicatrices parenquimatosas del lóbulo superior izquierdo. Nódulo pulmonar de naturaleza indeterminada.